TC de tórax
Hallazgos: Árbol traqueo bronquial principal permeable. Pulmones adecuadamente insuflados, no se observa foco de condensación ni nódulos sospechosos. Finas bandas parenquimatosas y leve aumento atenuación en vidrio esmerilado en la base del hemitórax izquierdo. No se observa derrame pleural. Superficie pleural y pericárdica sin alteraciones. Corazón de tamaño normal. Grandes vasos mediastínicos de trayecto y calibre conservados. No se observan linfonodos mediastínicos aumentados de tamaño. No se observan lesiones óseas de aspecto traumático ni infiltrativas. Cambios degenerativos de columna dorso lumbar. Esteatosis hepática difusa como hallazgo incidental.
Impresión diagnóstica: Leves cambios inflamatorios en la base pulmonar izquierda. Cambios degenerativos de columna dorso lumbar.